Tomografía computada de tórax

Descripción de hallazgos:
Árbol traqueo bronquial principal permeable. No se observa focos de condensación ni nódulos pulmonares sospechosos. Corazón de tamaño normal. Leve cantidad de líquido pericárdico.. Superficies pleurales sin alteraciones. Grandes vasos mediastínicos de calibre y trayecto habituales. No se observa linfonodos aumentados de tamaño. Esqueleto torácico sin lesiones traumáticas ni infiltrativas. Pequeña hernia hiatal por deslizamiento.

Impresión diagnóstica:
Pequeña hernia hiatal.